Tomografía computada de tórax

Hallazgos:
Árbol traqueo-bronquial principal permeable. Banda atelectásica en lóbulo inferior izquierdo. Pulmones sin imágenes de condensación ni nódulos sospechosos. Superficies pleurales y pericardio sin alteraciones. Corazón de tamaño normal. Arteria pulmonar aumentada de calibre (31 mm) y dilatación de arteria bronquial derecha, posiblemente por un TEP previo. Resto de grandes vasos mediastínicos de calibre y trayecto conservado. Persiste la imagen paracardíaca derecha hipodensa, homogénea, ubicada en relación a la grasa epicárdica, la que no ha presentado variaciones en su tamaño. Espondilosis de la columna dorsal.

Impresión:
Examen sin hallazgos sugerentes de diseminación secundaria en el tórax. Quiste pericárdico derecho, sin variaciones respecto a estudio previo. Aumento de calibre de la arteria pulmonar.